Informe de TC de tórax
Hallazgos: Vía aérea principal permeable. Se observan focos parcheados de vidrio esmerilado de predominio perihiliares bilaterales. No se observan focos de condensación en el parénquima pulmonar. No se observan nódulos pulmonares mayores de 3 mm, en particular, no se observan nódulos cavitados. Grandes vasos mediastínicos de trayecto y calibre normales. Corazón de tamaño normal. No se observa derrame pericárdico. No se observan linfonodos mediastínicos aumentados de tamaño.
Impresión: Focos parcheados en vidrio esmerilado inespecíficos que pueden corresponder a focos inflamatorios o áreas de hemorragia alveolar.